Tomografía computada de tórax

Descripción de hallazgos:
Pulmones poco insuflados con múltiples nódulos pulmonares bilaterales, distribuidos azarosamente, de predominio en lóbulos inferiores y lóbulo medio, de hasta 10 mm, algunos de ellos con broncograma aéreo. Opacidad en el lóbulo superior derecho, asociado a bronquiectasias por tracción, de aspecto cicatricial. Condensación del lóbulo inferior izquierdo, asociado a disminución del volumen pulmonar, agrupamiento de bronquios y desplazamiento de la cisura. Colección hidroaéra pleural posterior derecha, de aproximadamente 80 x 36x 10 cms en los ejes transversal, anteroposterior y cefalocaudal respectivamente. En la pleural parietal izquierda se observa material denso distribuido difusamente, compatible con pleurodesis, asociado a leve cantidad de derrame pleural Leve enfisema centrolobulillar de predominio lóbulos superiores. Grandes vasos mediastínicos de trayecto y calibre normal. Adenopatías prevasculares, de hasta 22 mm, la cuál contacta el tronco de la arteria pulmonar. No se observa otros linfonodos mediastínicos aumentados de tamaño. Corazón de tamaño normal. Múltiples lesiones escleróticas costales, vertebrales y esternales, distribuidas difusamente. Hígado aumentado de tamaño con múltiples lesiones hipodensas que reemplazan el parénquima pulmonar, asociado a líquido libre intraabdominal.

Impresión diagnóstica:
Colección hidroaéra pleural derecha. Condensación atelectásica del lóbulo inferior izquierdo. Compromiso metastásico difuso pulmonar, hepático, óseo y adenopatías prevasculares según lo descrito. Opacidad de aspecto cicatricial en el lóbulo superior derecho. Puede ser post radioterapia. Leve enfisema centrolobulillar de predominio lóbulos superiores.